TC DE TÓRAX
DESCRIPCIÓN DE HALLAZGOS: Vía venosa central subclavia izquierda, con su extremo distal, aparentemente en la vena cava superior. Gran derrame pleural a derecha, asociado a atelectasia del lóbulo inferior y medio derechos. A izquierda se aprecia moderado derrame pleural, asociado a atelectasia de los segmentos basales posterior y lateral izquierdos. No se observan focos de condensación ni nódulos mayores a 3 mm en las porciones visibles del parénquima pulmonar. Derrame pericardico, con aparente menor volumen de la cavidades derechas. Se observa contenido líquido en el mediastino en moderada cantidad. Grandes vasos mediastínicos de trayecto y calibre normales, en este estudio sin medio de contraste. Leve neumomediatino, de causa no evidente. No se observan linfonodos mediastínicos aumentados de tamaño. Esqueleto torácico sin lesiones.
IMPRESIÓN: Severo y moderado derrame pleural derecho e izquierdo, respectivamente, con atelectasia del parénquima pulmonar adyacente según lo descrito. Moderado derrame pericardico, con aparente menor volumen de la cavidades derechas. Leve neumomediatino, de causa no evidente.